Tomografía computada de tórax
Descripción de hallazgos: Arbol traqueo bronquial principal permeable. No se observa nódulos pulmonares mayor a 3 mm. Derrame pleural izquierdo de moderada cuantía, en rango líquido, asociado a atelectasia en el lóbulo inferior izquierdo. Corazón de tamaño normal. Superficies de pericardio sin alteraciones. Grandes vasos mediastínicos de trayecto y calibre normal. Ateromatosis aórtica. No se observan linfonodos mediastínicos aumentados de tamaño. Fracturas múltiples en el arco posterior, desde la 3a y la 11a costilla, las cuales presentan fenómenos de consolidación, la tercera, cuarto y sexta costilla en su arco posterior. Desde la tercera a la décima costilla izquierda en su segmento medio se observan cabalgadas y desplazadas al interior de la cavidad torácica. Fractura conminuta de cuerpo de escápula izquierda a nivel de la fosa infra espinosa sin desplazamiento significativos ni compromiso articular. Arcos costales derechos sin alteraciones.
Impresión: Fracturas costales múltiples izquierdas con cabalgamiento y desplazamiento significativo de algunas de ellas hacia la cavidad torácica. Derrame pleural izquierdo de moderada cuantía, asociado a atelectasia en el lóbulo inferior. Fractura de cuerpo escapular izquierdo.